Hallazgos:
Árbol traqueobronquial principal permeable. Tenues opacidades centrolobulillares en lóbulos superiores asociada a trazas de enfisema, consistente con bronquiolitis respiratoria. Nódulo sólido adosado a pleura diafragmática en lóbulo inferior derecho, de aproximadamente 8 mm, en imagen 222. Nódulo de 4 mm en lóbulo inferior izquierdo (imagen 221). Los nódulos descritos no han variado y no observo nuevos nódulos. No hay adenopatías mediastínicas. Calcificación leve de la aorta torácica. Corazón de tamaño normal. No observo alteraciones de la pleura, ni pericardio.

Impresión:
Nódulos pulmonares de aspecto benigno (posibles linfonodos) que no han variado. Calcificación ateromatosa leve de la aorta torácica. Mínimo enfisema asociado a signos de bronquiolitis respiratoria.